TC DE TÓRAX

HALLAZGOS:
Aorta torácica de calibre y trayecto conservados en todos sus segmentos. Las medidas aproximadas de la aorta son 21 mm en anillo, 32 mm en porción sinusal, 25 mm en unión sino tubular, 29 mm en aorta ascendente, 22 mm en istmo y 21 mm en aorta descendente. Tronco de la arteria pulmonar de 23 mm de diámetro. Corazón de tamaño normal. No se observan linfonodos mediastínicos aumentados de tamaño. Linfonodos axilar e hiliar derechos calcificados. Superficies pleurales y pericardio sin alteraciones. Árbol traqueo-bronquial principal permeable. Pulmones sin imágenes de condensación ni nódulos mayores de 5 mm. Tenues opacidades lineales bibasales, posiblemente por hipoinsuflación. Esqueleto torácico sin lesiones infiltrativas evidentes.

IMPRESIÓN:
Examen sin hallazgos patológicos significativos.